TC de tórax

Hallazgos:
Aorta torácica de trayecto y calibre conservado, sin defectos de llene ni dilataciones aneurismáticas. No se observan flaps de disección, signos de estenosis ni alteraciones parietales significativas. Troncos supraaórticos de configuración habitual, permeables y de calibre normal. En este estudio no dirigido, el árbol arterial pulmonar evaluable no presenta defectos de llene compatibles con trombos. Tronco de la arteria pulmonar de 24 mm de diámetro. Cámaras cardiacas de tamaño conservado. Superficies pleurales y pericardio sin alteraciones. Árbol traquebronquial principal permeable. Pulmones sin imágenes de condensación ni nódulos sospechosos. No se observan linfonodos mediastínicos aumentados de tamaño.Esqueleto torácico sin lesiones agresivas.

Impresión:
Estudio sin hallazgos de significado patológico